Tomografía computada de tórax
Hallazgos: Contraste óptimo de arteria pulmonar, no se observa defectos de llenado en sus ramas principales que sugieran trombos. Tronco arterial pulmonar de calibre normal. Corazón de tamaño normal, no se observa derrame pericárdico. Aorta torácica permeable de calibre normal. No se identificó adenopatías ni derrame pleural. Vía aérea principal permeable. No se observa focos de condensación ni nódulos de carácter sospechoso. Catéter central derecho de inserción periférica con extremo distal en vena cava superior.
Impresión: Sin evidencia de tromboembolismo pulmonar.